Informe de TC de tórax

Hallazgos:
Árbol tráqueo-bronquial principal permeable. Grandes vasos mediastínicos de trayecto y calibre normal. Trombo periférico anterior en la vena innominada, sin obstrucción significativa del flujo. Atelectasia parcial y condensación de segmentos basales izquierdos, de menor cuantía que en estudio anterior. Nódulo de 7 mm paracisural en segmento lingular inferior de lóbulo superior izquierdo. Nódulo subpleural sólido bien definido de 8mm en segmento basal posterior derecho. No se observa derrame pleural. No se observa linfonodos mediastínicos aumentados de tamaño. Corazón de tamaño normal. Leve derrame pericárdico, de menor cuantía. Cambios degenerativos columna dorsal y articulaciones costovertebrales.

Impresión:
Condensación y atelectasia parcial basal izquierda, de menor magnitud que en estudio previo. Leve derrame pericárdico Trombosis parcial de vena innominada. Nódulos pulmonares de naturaleza indeterminada.